Informe de TC de tórax

Hallazgos:
Tráquea permeable. Ocupación completa del lumen del bronquio fuente izquierdo por contenido hipodenso. Atelectasia global del pulmón izquierdo. Extenso derrame pleural izquierdo y leve a derecha, con desviación de las estructuras de la línea media hacia la derecha. El campo pulmonar derecho se encuentra disminuido de volumen, con algunas opacidades en vidrio esmerilado de distribución en parche y leve engrosamiento del intersticio axial. No se observa neumotórax. Grandes vasos mediastínicos de calibre conservado. Corazón de tamaño normal. Linfonodos mediastínicos de tamaño conservado. Reservorio de pared torácica anterior izquierda con catéter con extremo en vena innominada izquierda. Lesiones líticas que comprometen la mandíbula derecha, clavículas, esternón, arcos costales bilaterales y columna dorsal. Leve dilatación de la vía biliar intra y extrahepática.

Impresión:
Atelectasia global del pulmón izquierdo con signos de obstrucción bronquial, posiblemente por secreciones. Derrame pleural masivo izquierdo y leve a derecha. Algunos signos de edema intersticial del pulmón derecho. Lesiones líticas mandibulares y del esqueleto torácico compatibles con implantes secundarios.